DESCRIPCIÓN DE HALLAZGOS:
Se logra adecuada opacificación de arteria pulmonar y ramas segmentarias. No se observan defectos de llene luminales sugerentes de trombo. Arteria pulmonar de calibre normal (27 mm) a nivel de la bifurcación. Cámaras cardiacas aumentadas de tamaño, sin desviación septal y con relación VD/VI menor a 1. Grandes vasos mediastínicos de calibre normal. Placas de ateroma calcificadas aórticas. Pulmones hipoinsuflados. Árbol traqueo-bronquial principal permeable, con secreciones en la carina. Se identifica dilatación y engrosamiento irregular de bronquios de segmentos posteriores bilaterales, tanto superiores como inferiores, asociado a disminución de volumen y condensaciones atelectásicas de dichos segmentos, levemente menos acentuado respecto a examen previo. No se observa derrame pleural ni neumotórax. No se observa linfonodos mediastínicos aumentados de tamaño. Acuñamiento de cuerpo vertebral dorsal bajo, con fracturas osteoporóticas mas marcada en T9, sin cambios.

IMPRESIÓN:
Examen sin evidencias de tromboembolismo pulmonar. Resto del examen sin cambios significativos respecto a examen previo.